Hallazgos:
Árbol tráqueo-bronquial principal permeable. No se observa focos de condensación. Nódulos pulmonares bilaterales. Se comparan los nódulos ubicados en los siguientes segmentos: (medida anterior en paréntesis) - Apico posterior del lóbulo superior izquierdo: 4 mm (4mm). - Basal lateral lóbulo inferior izquierdo: 4 mm ( 4 mm). - Basal posterior lóbulo inferior derecho, 4 mm ( 4 mm). - Basal lateral lóbulo inferior derecho: 3 mm (3 mm). - Se observa un nódulo subpleural en el segmento basal posterior del lóbulo inferior izquierdo, que mide 4 mm actualmente, anteriormente medía 3. - No se observa linfonodos mediastínicos aumentados de tamaño. No se observa derrame pleural ni neumotórax. Corazón de tamaño conservado. Grandes vasos mediastínicos permeables, de calibre conservado.

Impresión:
Control de nódulos pulmonares estables al comparar con estudio previo